Informe de TC de tórax

Hallazgos:
Arteria pulmonar permeable y de calibre normal al igual que ramas principales. Sin embargo se observa contenido hipodenso en el lumen de rama segmentaria basal posterior derecha. Aorta permeable Catéter venoso yugular con extremo distal e aurícula derecha. Se observan atelectasias basales bilaterales Derrame pleural bilateral de mayor cuantía a izquierda. Corazón de tamaño normal.

Impresión diagnóstica:
Evidencias de TEP en relación a ramas segmentaria basal posterior derecha Derrame pleural bilateral